HALLAZGOS:
Se logra adecuado contraste a nivel de arteria pulmonar y ramas segmentarias. No se observan defectos de llene sugerentes de trombos. Arteria pulmonar a nivel de la bifurcación de calibre aumentado, mide 32 mm. Aorta con gruesas calcificaciones parietales Cardiomegalia global. Árbol tráqueo-bronquial principal permeable. Pulmones bien insuflados, sin imágenes de condensación ni nódulos. En base izquierda se observa pequeñas atelectasias lineales. Leve derrame pleural bilateral Linfonodos pretraqueales e infracarinales levemente aumentados de tamaño. Edema generalizado.

IMPRESIÓN DIAGNÓSTICA:
Examen negativo para tromboembolismo pulmonar. Signos de hipertensión pulmonar. Ateromatosis aortica. Cardiomegalia. Leve derrame pleural bilateral. Lave aumento de tamaño de algunos linfonodos mediastínicos.